Informe de TC de tórax

Hallazgos:
Árbol tráqueo-bronquial principal permeable, con algunas calcificaciones parietales. Se identifican focos de relleno alveolar y algunas opacidades lineales de distribución peribroncovascular, en especial hacia el lóbulo medio y língula, asociado a múltiples opacidades en vidrio esmerilado de distribución centrolobulillar y también árbol en brote. Algunos cambios cicatriciales en ambos ápices con calcificaciones. Se identifica una bula en el segmento ápico-posterior izquierdo de 12 mm. Leve enfisema pulmonar paraseptal No se identifica neumotórax. Derrame pleural leve a derecha y laminar a izquierda. Algunas atelectasias pasivas basales bilaterales. Se identifican algunos linfonodos prominentes paratraqueales y subcarinales. Ninguno de ellos sobrepasa los 10 mm de diámetro menor. Sonda transesofágica con su extremo distal avanzado hacia el estómago. Dispositivo de marcapaso y desfibrilador con sus electrodos posicionados en la aurícula derecha y ventrículo derecho, además de dos electrodos epicárdicos. No se identifica derrame derrame pericárdico. Catéter venoso yugular derecho con extremo distal en vena cava superior. Leve ateromatosis aórtica con algunas calcificaciones. No se identifican lesiones óseas traumáticas ni destructivas. Espondilosis dorsal.

Impresión:
Opacidades en vidrio esmerilado y escaso relleno alveolar bilateral que impresionan en contexto inflamatorio infeccioso. Derrame pleural bilateral mayor a derecha.